HALLAZGOS:
Tráquea y bronquios permeables. No se identifican focos de condensación ni nódulos sospechosos. Superficies pleurales normales. Aorta torácica y arteria pulmonar de calibre conservado. Placas de ateroma en la pared aórtica. Corazón de tamaño normal. Calcificaciones en la válvula aórtica. Linfonodos hiliares y mediastínicos de tamaño normal. Estructura ósea sin lesiones. Mastectomía derecha.

IMPRESIÓN DIAGNÓSTICA:
Examen sin hallazgos sugerentes de diseminación en el tórax